TC de tórax

Hallazgos:
Árbol traqueo-bronquial principal permeable. Pulmones adecuadamente insuflados, sin imágenes de condensación. Atelectasias subsegmentarias bibasales. Nódulos en vidrio esmerilado en el segmento apical del LSD de 6 y 9 mm (imagen 38 y 51), en el segmento superior del LID de 7 mm (imagen 77). Superficies pleurales y pericardio sin alteraciones. Corazón de tamaño normal. Grandes vasos mediastínicos de trayecto y calibre normales. Algunas placas calcificadas de ateroma en arco aórtico, aorta descendente y origen de la subclavia izquierda. Linfonodos paratraqueales bilaterales de hasta 6 mm y otro hiliar derecho de 7 mm. Cambios degenerativos en columna dorsal. Hemangioma vertebral de L2. Nódulo tiroideo de 24 mm en el lóbulo izquierdo.

Impresión:
Nódulos en vidrio esmerilado a derecha, de naturaleza indeterminada. Leve ateromatosis aórtica. Nodulo tiroideo.